TC DE TÓRAX

HALLAZGOS:
Arbol traqueobronquial permeable. Grandes vasos mediastinicos de calibre y trayecto normal Enfisema paraseptal y centrilobulillar bilateral, mas evidente en los lóbulos superiores. Patrón de opacidades lineales periféricas con retículo intralobulillar y bronquiolectasias por tracción, bilaterales, periféricas, con áreas de respeto subpleural y gradiente ápicocaudal. No se observan nódulos pulmonares de tamaño significativo. No se observa derrame pleural. Adenopatías mediastínicas paratraqueales inferiores bilaterales de hasta 12 mm. Corazón de tamaño normal. Calcificaciones parietales aórticas. No se observan lesiones óseas toráxicas destructivas. Nodulo hipodenso tiroideo derecho.

IMPRESIÓN DIAGNÓSTICA:
Enfisema pulmonar asociado a fibrosis. Adenopatias mediastinicas. Ateromatosis aórtica. Nódulo tiroideo.